Informe de TC de tórax

Descripción de hallazgos:
Árbol traqueo-bronquial principal permeable. Tubo traqueal bien posicionado, con extremo distal a 43 mm de la carina. Se mantienen las atelectasias segmentarias de ambos lóbulos inferiores, con reexpansión parcial a izquierda. No han aparecido focos de condensación. Disminución del derrame pleural izquierdo, actualmente de leve cuantía. Corazón de tamaño normal, con relación VD/VI < 1. Ateromatosis coronaria. Ha aparecido escaso derrame pericárdico. Tronco de la arteria pulmonar mide 30 mm, sin cambios. Persiste la imagen hipodensa suboclusiva en la arteria para el segmento anterior del LSD, parcialmente visible hacia las ramas subsegmentarias. Aorta de calibre normal. Ateromatosis aórtica y supraórtica. Catéter venoso yugular derecho con extremo distal en vena cava superior. Catéter venoso de inserción periférica izquierdo con extremo distal en aurícula derecha. No se observan linfonodos mediastínicos aumentados de tamaño. Esqueleto torácico sin lesiones de aspecto agresivo. Sonda enteral con extremo distal infradiafragmático.

Impresión diagnóstica:
Control de tromboembolismo pulmonar segmentario derecho, sin signos de sobrecarga ventricular derecha. Atelectasias segmentarias de ambos lóbulos inferiores, con reexpansión parcial a izquierda. Derrame pleural izquierdo de leve menor cuantía. Derrame pericárdico leve. Resto del estudio sin cambios significativos a consignar.